Hallazgos:
Árbol traqueo-bronquial principal permeable, asociado a engrosamiento de la pared de bronquios principales y bronquiectasias. Ambos pulmones presentan imágenes de engrosamiento lineal de los septos y el intersticio intralobulillar, de predominio subpleural y más evidente de en ambas bases donde se asocia a retículo y bronquioloectasias por tracción. Imagen quística de 14 mm en segmento superior del lóbulo inferior derecho. No se observa imágenes de condensación ni nódulos sospechosos. Superficies pleurales y pericardio sin alteraciones. Cardiomegalia global severa. Desfibrilador implantable y resincronizador, con coils en VCS y VD, electrodo en aurícula, ventrículo derecho, y rama posterolateral del seno coronario. Reflujo espontáneo de medio de contraste a venas suprahepáticas. Ateromatosis marginal aórtica, de vasos supraaórticos y coronaria. Aumento de calibre de la arteria pulmonar, mide 35 mm en el tronco. Grandes vasos mediastínicos de trayecto y calibre normales. No se observan linfonodos mediastínicos aumentados de tamaño. Esqueleto torácico sin lesiones destructivas.

Impresión diagnóstica:
No se demostró evidencia de diseminación torácica de primario conocido. Enfermedad pulmonar intersticial con elementos de fibrosis. Cardiomegalia global. Ateromatosis aortocoronaria.